Tomografía computada de tórax
Hallazgos: Árbol tráqueo-bronquial principal permeable. Grandes vasos mediastínicos de trayecto y calibre normal. Pulmones bien insuflados, sin imágenes de condensación. Áreas parcheadas de mayor atenuación en vidrio esmerilado, que se hacen mas evidente en espiración, compatible con zonas de atrapamiento aéreo. Pequeñas bandas atelectásicas basales posteriores bilaterales. Nódulo sólido de 5 mm en el segmento lateral del lóbulo medio. No se observa derrame pleural. Linfonodos mediastínicos normales. Corazón de tamaño normal. Placas de ateromas calcificadas en aorta ascendente, arco, descendente y arterias coronarias.
Impresión: El patrón en mosaico descrito es compatible con enfermedad obstructiva de la vía aérea pequeña. Nódulo sólido en el lóbulo medio de naturaleza indeterminada. Ateromatosis aórtica y de arterias coronarias.